DESCRIPCIÓN DE HALLAZGOS: Árbol traqueo bronquial principal permeable. Grandes vasos mediastínicos de trayecto y calibre normal. Pulmones adecuadamente insuflados. No se observan imágenes de condensación ni nódulos. No se observan linfonodos mediastínicos aumentados de tamaño. No se observa derrame pleural. Corazón de tamaño.
IMPRESIÓN: Examen sin hallazgos de significado patológico.